TC DE TÓRAX
HALLAZGOS: Lobectomía inferior derecha. Se observa un pequeño trayecto filiforme en relación al muñón del lóbulo inferior derecho que determina en fondo ciego, sin cambios con respecto a examen previo. Enfisema centrolobulillar en escasa cantidad predominantemente en ambos lóbulos superiores. Resto de árbol tráqueo-bronquial principal permeable. No se observo linfonodos mediastínicos aumentados de tamaño. Estructuras vasculares mediastínicas sin alteraciones. No se observan focos de condensación ni nódulos pulmonares. Corazón de tamaño normal. Glándula tiroides aumentada de tamaño, sin cambios con respecto a examen previo.
IMPRESIÓN: Control de cáncer pulmonar derecho operado, sin cambios con respecto a examen previo. Bocio.